Informe de TC de tórax
Descripción de hallazgos: Árbol tráqueo bronquial principal permeable. Los nódulos visibles en tomografía previa se observan de mayor tamaño . P.ej. un nódulo del lóbulo medio que medía 3 mm mide 6 mm (imagen 199. Un nódulo basal medial en el lóbulo inferior derecho de 8 mm, mide 10 mm. Nódulo. No se observan aparición de otros nódulos pulmonares. No observo focos de condensación. Superficie pleural y pericardio sin alteraciones. Corazón de tamaño normal. Grandes vasos mediastínicos de trayecto y calibre conservado. El tronco de la arteria pulmonar mide 24 mm. Ateromatosis aórtica. No observo linfonodos mediastínicos mayores a 10 mm. Esqueleto torácico sin lesiones traumáticas ni destructivas. Granuloma calcificado hepático.
Impresión: Nódulos pulmonares de mayor tamaño con respecto a estudio previo, compatible con implantes secundarios. Ateromatosis aórtica.